TC DE TÓRAX

HALLAZGOS:
Examen técnicamente adecuado, con buena opacificación de la arteria pulmonar y sus ramas. No se observa defectos de llene en el árbol arterial pulmonar compatibles con trombos. Tronco de la arteria pulmonar de 25 mm de diámetro. Cámaras cardiacas de tamaño conservado, con relación VD/VI < 1. Pericardio sin alteraciones. Calcificaciones en arterias coronarias. Restantes vasos mediastínicos de calibre conservado. Placas ateromatosas parcialmente calcificadas aórticas y en troncos supraaórticos. No se observa linfonodos mediastínicos mayores de 10 mm. Árbol traqueo-bronquial principal permeable. Secreciones traqueales y bronquios principales. Algunas bronquiectasias varicosas en el pulmón izquierdo. Engrosamiento pleuroparenquimatoso apical bilateral simétrico. Bronquiectasias cilíndricas y varicosas de los segmentos apical y posterior del LSD, con tapones mucosos distales, asociados a focos de atenuación en vidrio esmerilado parcheados y de relleno alveolar periféricos. Se observan imágenes similares en segmento lateral del lóbulo medio. En ambas bases, comprometiendo los segmentos basales posterior y parcialmente el lateral, se observan atelectasias y derrame pleural, leve a derecha y laminar izquierdo. Foco en relleno alveolar mal definido del lóbulo inferior derecho, con algunas opacidades de relleno alveolar peribronquiolares en el segmento superior y ocupación bronquial por contenido hipodenso. Leve enfisema pulmonar paraseptal. Esqueleto torácico sin evidencia de lesiones traumáticas ni destructivas. Catéter epicutáneo izquierdo con extremo distal en aurícula derecha. Pequeñas calcificaciones mamarias bilaterales.

IMPRESIÓN DIAGNÓSTICA:
Examen sin evidencias de tromboembolismo pulmonar. Secuelas actínicas en lóbulos superiores. Bronquiectasias bilaterales. Focos de relleno alveolar y vidrio esmerilado en el lóbulo medio y lóbulo superior derecho, reflejando proceso infeccioso actual. También hay un foco de condensación en el lóbulo inferior derecho. Considerar origen aspirativo. Derrame pleural bilateral. Ateromatosis aórtica coronaria. Enfisema pulmonar.